Informe de TC de tórax
Hallazgos: Árbol tráqueo-bronquial principal permeable. Pulmones insuflados, sin imágenes de condensación ni nódulos pulmonares de aspecto sospechoso mayores de 5 mm. Grandes vasos mediastínicos de trayecto y calibre normal. Placas calcificadas en porción sinusal de la aorta, tronco braquiocefálico y arteria subclavia derecha Pericardio sin alteraciones. No se observa derrame pleural ni neumotórax. Corazón de tamaño normal. No se observa linfonodos mediastínicos aumentados de tamaño. Fracturas costales con signos de consolidación en evolución a derecha de los arcos 2° y 6°. Fracturas costales izquierdas de los arcos 3°, 9ª y 10º de aspecto reciente. Divertículos de colon sin signos de complicación.
Impresión diagnóstica: Fracturas costales derechas con signos de consolidación en evolución. Fractura costales izquierdas de aspecto reciente. Diverticulosis colónica.